INFORME DE TC DE TÓRAX

DESCRIPCIÓN DE HALLAZGOS:
Aorta torácica, tanto en sus segmentos ascendente, arco áortico y descendente permeable, de calibre conservado. Pequeñas placas ateromatosas calcicas parietales no estenóticas, no se observa áreas de estenosis ni defectos de llene sugerente de trombo. No hay signos de diseccion de aorta toracica ni de la porcion visible de aorta abdominal. Ramas del arco áortico tronco braquiocefalico, arteria subclavia izquierda y carótida común izquierda permeables de calibre conservado. Pequena placa ateromatosa calcica en origen de tronco braquiocefalico, sin áreas de estenosis. En cortes abdominales altos, flap de disección de arteria mesenterica superior, sin extensión evidente a ramas visibles, no hay ramas visibles que se originen del lumen falso. Arteria pulmonar y ramas principales permeables, de calibre conservado, sin defectos de llene sugerente de trombo. Dos pequeños linfonodos calcificados subcarinal y peribronquial izquierdo. En segmento superior(apical) de ambos lóbulos superiores bandas atelectásicas, finas, laminares con signos de bronquiolectasias, como fenómeno posiblemente residual. Formaciones hipodensas renales, posiblemente quisticas.

IMPRESIÓN:
Signos de disección de arteria mesenterica superior. En cortes abdominales altos no hay compromiso evidente de vitalidad de asa, de estimarse clínicamente necesario pudiera ser de utilidad AngioTC de abdomen y pelvis. Enfermedad ateromatosa calcica de aorta torácica, sin áreas de estenosis de escasa cuantía. Compromiso de origen de tronco arterial braquicefalico sin áreas de estenosis. Formaciones hipodensas renales, posiblemente quisticas.